Hallazgos:
Árbol tráqueo-bronquial principal permeable. Grandes vasos mediastínicos de trayecto y calibre normales. Aorta ascendente mide 30mm, y su porcion descendente alcanza los 29mm. Tronco de arteria pulmonar mide 27mm. Extensas calcificaciones parietales de aorta y arterias coronarias. Pulmones bien insuflados, sin imágenes de condensación, con leve enfisema paraseptal y centrolobulillar de predominio en lóbulos superiores. Nódulo sólido de 5 mm en el segmento lateral del LM, sin cambios respecto de exámenes anteriores. Nódulo sólido de 4 mm en el segmento ápico-posterior de LSI sin cambios. Nódulo sólido de 2mm, en el segmento posterior del LSD, sin cambios. Nódulos calcificados en LM de hasta 7 mm. No se observa derrame pleural. Adenopatías pretraqueales calcificadas.de hasta 13 mm. Corazón de tamaño normal. Sin imágenes sugerentes de engrosamiento ni derrame pericárdico. Puentes aortocoronarios. Suturas de esternotomía continuas. Aumento de volumen tiroideo, a expensas del lóbulo derecho.

Impresión:
Control de nódulos pulmonares, sin variaciones significativas respecto a estudios anteriores. Enfisema pulmonar leve. Aterosclerosis aortica y de arterias coronarias. Aumento de volumen tiroideo